TOMOGRAFÍA COMPUTADA DE TÓRAX

HALLAZGOS:
Tráquea y bronquios principales permeables. No se observa foco de condensación. Tenues densidades mal definidas micronodulares periféricas en los lóbulos superiores, que pueden estar en relación con hábito tabáquico. Mínimo enfisema centrolobulillar. No se observa nódulos pulmonares sospechosos. Superficie pleural sin alteraciones. Pericardio fino. Grandes vasos mediastínicos de calibre y trayecto normal. Placas ateromatosas calcificadas en aorta y vasos supraaoórticos. Corazón de tamaño normal. Ateromatosis calcificada en las coronarias. No se observa lesiones óseas infiltrativas ni traumáticas. Leve acuñamiento anterior de los cuerpos vertebrales T6 y T7. Cambios degenerativos en columna dorsal. Glándula tiroides aumentada de tamaño, con extensión intratorácica del lóbulo izquierdo y algunos nódulos bilaterales. Pequeña hernia diafragmática posterior izquierda con contenido adiposo. Pequeñas calcificaciones mamarias derechas. Nódulo suprarrenal izquierdo, no caracterizable por artefacto por movimiento respiratorio. Nódulo renal izquierdo hipodenso de aspecto quístico.

IMPRESIÓN DIAGNÓSTICA:
Ateromatosis aortocoronaria. Mínimo enfisema pulmonar. Bocio intratorácico.